Informe de TC de tórax
Descripción de hallazgos: Árbol traqueo-bronquial principal permeable, con engrosamiento de las paredes bronquiales de forma bilateral. Enfisema centrolobulillar moderado de predominio en ambos lóbulos superiores. Nódulos centrolobulillares en vidrio esmerilado con morfología de árbol en brote de predominio en lóbulo inferior izquierdo. Pequeña atelectasia en segmento anterior del lóbulo superior derecho. Nódulos pulmonares sólidos en lóbulo superior e inferior derechos (imagen 71) Superficies pleurales y pericardio sin alteraciones. Corazón de tamaño normal. Ateromatosis coronaria. Grandes vasos mediastínicos de trayecto y calibre normales. No se observan linfonodos mediastínicos aumentados de tamaño. Esqueleto torácico sin lesiones traumáticas ni infiltrativas.
Impresión: Signos de bronquiolitis infecciosa predominantemente en lóbulo inferior izquierdo. Moderado enfisema pulmonar. Atelectasias segmento anterior del lóbulo superior derecho. Nódulos pulmonares derechos, inespecíficos.